Hallazgos: Tráquea y bronquios principales permeables. Bronquiectasias cilíndricas y tapones mucosos en LSD y LM. Opacidad nodular en vidrio esmerilado de 5 mm en el segmento basal posterior del lóbulo inferior derecho (imagen 304), sin cambios. Densidades lineales en el LSD y banda densa periférica en el segmento basal anterior del LID asociadas a bronquielectasias, de aspecto residual y sin cambios. No han aparecido focos de condensación ni nódulos sospechosos. Enfisema centrolobulillar estable. Superficies pleurales sin alteraciones. Cardiomegalia global, con dilatación biventricular y de la AI. No se aprecia derrame pericárdico. Calcificaciones coronarias. Grandes vasos mediastínicos de calibre y trayecto conservados. Ateromatosis mixta aórtica y supaaórtica. No se observa linfonodos hiliares ni mediastínicos aumentados de tamaño. Bocio tiroideo con numerosos nódulos bilaterales hipodensos. Pequeña hernia de Bochdalek izquierda no complicada. Esqueleto óseo visible sin lesiones de aspecto agresivo. Cambios degenerativos de la columa cérvico-dorsal.
Impresión: Opacidad nodular del LID y cambios cicatriciales sin cambios. Leve enfisema pulmonar estable. Cardiomegalia con dilatación biventricular y de la AI. Ateromatosis aortocoronaria y de troncos supraaórticos. Bocio multinodular sin cambios.